INFORME DE TC DE TÓRAX
DESCRIPCIÓN DE HALLAZGOS: Árbol traqueo bronquial principal permeable. Pulmones con moderado enfisema centrolobulillar y paraseptal en los lóbulos superiores, asociado a engrosamiento intersticial de tipo reticular de predominio en la periferia de los lóbulos inferiores y tenues opacidades en vidrio esmerilado sin cambios significativos en comparación a examen previo. Múltiples granulomas calcificados bilaterales. El nódulo basal izquierdo corresponde también a un nódulo cálcico que no presenta cambios. Corazón y vasos mediastínicos de calibre normal. Aorta torácica elongada con dilatación aneurismática de la aorta ascendente con un diámetro transverso de aproximadamente 41mm. Pericardio de espesor conservado. Linfonodo subcarinal de 7mm, levemente menor que en examen previo y pratraqueal inferior izquierdo, de 8mm, sin cambios. No observo adenopatías mediastínicas. Esqueleto torácico sin lesiones óseas destructivas. Imagen esclerótica en el cuarto arco costal izquierdo, que puede corresponder a un foco de enostosis.
IMPRESIÓN: Nódulo basal izquierdo estable. Granulomas calcificados. Enfisema asociado a bronquiolitis respiratoria con fibrosis. Dilatación de la aorta ascendente.